TC de tórax

Hallazgos:
Aorta torácica de calibre y trayecto conservado en todos sus segmentos. Ateromatosis parcialmente calcificada aorto- iliaca y de troncos supraaórticos. Los orígenes de los troncos supraaórticos se encuentran permeables. El origen del tronco celíaco se encuentra a nivel paramediano izquierdo inmediatamente por sobre el pilar diafragmático izquierdo, está permeable y es de calibre normal. Medidas de la aorta (estudio no gatillado): - Anillo valvular: 27 x 19 mm. - Porción sinusal: 31 x 24 x 25 mm. - Unión sinotubular: 27 x 25 mm. - Aorta ascendente proximal: 30 mm. - Aorta ascendente distal: 29,5 mm. - Arco aórtico transverso: 25 mm. - Arco aórtico distal: 26 mm. - Istmo: 24,7 mm. No se observa hematomas parietales ni flap de disección. Tronco de la arteria pulmonar de 21 mm de diámetro. Corazón de tamaño normal. Linfonodos mediastínicos de tamaño normal. Superficies pleurales y pericardio sin alteraciones. Árbol tráqueo bronquial principal permeable. Pulmones adecuadamente insuflados, sin imágenes de condensación ni nódulos mayores a 4 mm. Esqueleto torácico sin lesiones óseas traumáticas ni infiltrativas evidentes.

Impresión diagnóstica:
Ateromatosis aortoiliaca y de troncos supraaórticos.